Descripción de hallazgos: Árbol traqueo principal permeable. Engrosamiento bronquial bilateral. Menor expansión de campo pulmonar izquierdo. Múltiples imágenes de granulomas menor a 3 mm en ambos campos pulmonares. Tenue patrón de engrosamiento septal en la regiones apicales y basales. Aumento atenuación en vidrio esmerilado con patrón en mosaico. Foco de atrapamiento aéreo en el LM. Leve dilatación bronquial en el lóbulo medio, língula y segmentos posteriores de lóbulos inferiores. Escasas imágenes de enfisema centrolobulillar y paraseptal en lóbulos superiores, asociado a tenues opacidades nodulares centrolobulillares. Pequeña atelectasia subsegmentaria lóbulo medio y língula. Superficies pleurales y pericardio sin alteraciones. Corazón de tamaño aumentado a expensas principalmente del VI., con imágenes compatibles con cirugía de revascularización. Grandes vasos mediastínicos de trayecto normal. Dilatación en la raíz y tronco (35 mm) de la arteria pulmonar. Ateromatosis cálcica de la aorta y troncos arteriales supra aórticos. No se observa linfonodos mediastínicos aumentados de tamaño. Fractura consolidada de la sexta y séptima costilla izquierda, lo que genera una desviación intratorácica de la pleura subyacente. Asas de esternotomia alineadas. No se observan otras lesiones traumáticas o destructivas.
Impresión diagnóstica: Enfisema pulmonar y signos de enfermedad bronquiolar e intersticial asociada a tabaco (RIBLD) Cardiopatía coronaria. Cardiomegalia. Signos de hipertensión pulmonar. Hallazgos de congestión vascular pulmonar. Ateromatosis de la aorta.